Descripción de hallazgos:
En el parénquima pulmonar se observan múltiples nódulos de distintos tamaños, compatibles con metástasis. A derecha el mayor de ellos se ubica en el segmento medial del lóbulo inferior, mide 6,9 mm y a izquierda el de mayor tamaño se ubica en el segmento lateral, mide 11 mm. Superficies pleurales normales. Grandes vasos de configuración y calibre conservado. Corazón de tamñao normal. No se observa linfonodos hiliares o mediastínicos aumentados de tamaño. Tiroides aumentada de tamaño.

Impresión:
Nódulos pulmonares bilaterales compatibles con metástasis.